Descripción de hallazgos:
Arbol tráqueo bronquial principal permeable. No se observan imágenes de condensación ni nódulos pulmonares sospechosos. Pequeño nódulo de 2 mm en segmento basal lateral del lóbulo inferior izquierdo. Finas bandas densas en el segmento lingular inferior. No se observa neumotórax. Derrame pleural laminar bilateral. No se observan linfonodos mediastínicos mayores de 10 mm. Adenopatía retrocrural derecha de 14 mm. Corazón de tamaño normal. Leve derrame pericárdico. Grandes vasos mediastínicos de calibre normal, la aorta ascendente mide 32 mm. y el tronco de la arteria pulmonar 21 mm. Esófago-entero anastomosis. Esqueleto óseo torácico sin alteraciones.

Impresión:
Adenopatía retrocrural derecha, de similares características con respecto a examen previo. Derrame pleural laminar bilateral y leve derrame pericárdico.